Descripción de hallazgos:
Tráquea y bronquios permeables y de calibre normal. Dos pequeños nódulos de 3 mm en el segmento basal anterior del lóbulo inferior derecho. Nódulo de 5 mm en el segmento anterior del lóbulo superior izquierdo. Opacidad nodular en el segmento anterior del lóbulo superior, paracisural izquierdo y en el segmento antero medial del lóbulo inferior izquierdo, no mayores de 5 mm No se observan focos de condensación. Superficies pleurales normales. Grandes vasos de configuración y calibre conservado. Corazón de tamaño normal. No se observan linfonodos hiliares o mediastínicos aumentados de tamaño. Linfonodos cervicales inferiores y axilares normales.

Impresión:
Pequeños nódulos y opacidades nodulares pulmonares de aspecto tomográfico indeterminado. No se observan otros hallazgos.